TC de tórax
Hallazgos: Tráquea y vía aérea principal permeable. Pulmones hipoinsuflados. Múltiples focos de atenuación en vidrio esmerilado y condensación parenquimatosa pulmonar, más confluentes hacia el aspecto superior y posterior de ambos campos pulmonares, con mayor compromiso a derecha. Derrame pleural bilateral, de moderada cuantía, algo mayor a derecha. Grandes vasos mediastínicos de configuración habitual. Linfonodos mediastínicos de hasta 19mm de diámetro mayor. Aorta torácica elongada, de calibre normal con calcificaciones parietales. Corazón aumentado de tamaño, sin signos de derrame pericárdico.
Impresión: Múltiples focos de atenuación en vidrio esmerilado y condensación pulmonar, asociado a adenopatías mediastínicas. Considerar etiología infecciosa. Derrame pleural bilateral.